TC DE TÓRAX

HALLAZGOS:
Vía aérea central permeable. Impactaciones mucosas de la vía aérea distal en los lóbulos superiores, especialmente a derecha. No se observa focos de condensación. Varios nódulos pulmonares que se controlan han aumentado discretamente de tamaño, 1 a 2 mm, p.ej. en el nódulo con broncograma aéreo del segmento anterior del lóbulo superior derecho que medía 12 mm ahora mide 14 mm y un nódulo peribroncovascular del segmento basal anteromedial del lóbulo inferior izquierdo aumentó de 11 a 13 mm de grado de todos nódulos sólidos de lóbulo superior izquierdo han disminuido en 1 mm (imágenes 164 y 146). No han aparecido otros nódulos. Bandas parenquimatosas bibasales. Superficie pleural lisa, no se observa derrame. Grandes vasos mediastínicos permeables y de calibre normal. Corazón de tamaño normal, leve cantidad líquido pericárdico. No se identifica adenopatías. Signos de mastectomía izquierda. No se observa lesiones óseas destructivas en el esqueleto torácico.

IMPRESIÓN DIAGNÓSTICA:
Leve aumento de tamaño de algunos y leve disminución de otros nódulos pulmonares. Resto sin cambios.